TC de tórax
Antecedentes clínicos: Linfoma de Hodgkin en tratamiento. No se cuenta con estudios previos para comparar.
Descripción de hallazgos: Tráquea y bronquios permeables. No se identifican focos de condensación o nódulos sospechosos. Superficies pleurales normales. Aorta torácica y arteria pulmonar de calibre conservado. Corazón de tamaño normal. Conjunto de adenopatías confluentes en la región paratraqueal derecha adyacente a la vena ácigos que en conjunto miden hasta 14 mm en el eje menor, . No se observan adenopatías en el mediastino anterior. Linfonodos cervicales inferiores y axilares normales. Esófago con contenido líquido y gas en su interior, de grosor conservado. Estructura ósea sin lesiones.
Impresión: Adenopatías paratraqueales derechas.